Informe de TC de tórax
Hallazgos: Árbol tráqueo-bronquial principal permeable. Gran dilatacion del esófago hasta su extremo distal. Presenta abundante contenido en su lumen. Numerosas opacidades centrolobulillares en ambos pulmones, algunas con configuración en árbol en brote Su distribución es predominantemente basal y posterior. Pequeños focos de condensación lobulillar y bandas atelectasicas en los lobulos inferiores, medio y língula. Impactación mucosa de algunos bronquios subsegmentarios. No se observa compromiso intersticial. Dilatacion del tronco de la arteria pulmonar (3,7 cm). Calcificaciones parietales en aorta ascendente y arco aortico. No se observa derrame pleural. No se observa linfonodos mediastínicos aumentados de tamaño. Corazón de tamaño normal. Derrame pericardico laminar.
Impresión: Mega esófago. Las alteraciones descritas son compatibles con compromiso inflamatorio de la vía aérea periférica, posiblemente por aspiración Hipertensión pulmonar. Derrame pericardico laminar Ateromatosis calcica aortica.